TC de tórax

Hallazgos:
Vía aérea principal permeable. No se observa imágenes de condensación. Pequeños nódulos pulmonares bilaterales menores de 4 mm. No se observa derrame pleural ni neumotórax. Grandes vasos mediastínicos de trayecto y calibre conservado, con algunas placas de ateroma parietales aórticas y en troncos supraaórticos. Corazón de tamaño normal. Calcificaciones en arterias coronarias. Linfonodos mediastínicos de tamaño normal. Pequeños nódulos hipodensos tiroideos izquierdos de hasta 5 mm.

Impresión:
Pequeños nódulos pulmonares bilaterales de naturaleza indeterminada. Ateromatosis cálcica aórtica, de troncos supraaórticos y arterias coronarias. Nódulos tiroideos izquierdos.